Tomografía computada de tórax
Hallazgos: Tráquea y bronquios principales permeables, de calibre normal. Numerosos focos en vidrio esmerilado redondeados de predominio periférico, de mayor densidad en los lóbulos inferiores. Nódulo sólido subpleural en segmento basal lateral del lóbulo inferior izquierdo, mide 9 mm (imagen 205) Atelectasias subsegmentarias en lóbulos inferiores. No se observa derrame pleural ni neumotórax. No se observa linfonodos mediastínicos mayores de 10 mm. Corazón de tamaño normal. Sin derrame pericárdico. Grandes vasos mediastínicos de trayecto y calibre normal. Disminución difusa de la densidad del parénquima hepático, sugerente de esteatosis. Pequeña hernia hiatal por deslizamiento.
Impresión diagnóstica: Hallazgos compatibles con neumonía multifocal, patrón típico covid-19. Nódulo pulmonar en segmento basal lateral del LII, indeterminado. Esteatosis hepática. Hernia hiatal.